Informe de TC de tórax

Descripción de hallazgos:
Tranquea y bronquios principales permeables. Se observan múltiples nódulos y masas bilaterales, cavitadas, comprometiendo todos los lóbulos pulmonares, las de mayor tamaño ubicadas en el lóbulo superior derecho, que miden hasta 6 cm y presentan un contenido con densidad de partes blandas. Condensación en el segmento posterior del lóbulo superior derecho, también cavitado. Derrame pleural bilateral leve. Grandes vasos mediastínicos de trayecto conservado. Leve dilatación del tronco de la arteria pulmonar, que mide 35mm. Corazón de tamaño conservado. Derrame pericardico moderado. Linfonodos mediastínicos e hiliares menores a 10mm. Línea venosa yugular derecha, con su extremo ubicado a nivel de la vena cava inferior Sonda enteral avanzada hasta el estomago. Calcificacion del tronco celiaco y rama arteria hepatica y esplenica. Atrofia renal bilateral.

Impresión:
Nodulos y condensación pulmonar cavitadas, compatibles con proceso infeccioso necrotizante, posiblemente de origen micotico. Derrame pleural bilateral, mayor a derecha. Moderado derrame pericaridico. Leve dilatacion del tronco de la arteria pulmonar..